Informe de TC de tórax
Descripción de hallazgos: Arbol tráqueo bronquial principal permeable. Pulmones parcialmente insuflados, sin imágenes de condensación. En el segmento basal lateral derecho se aprecia nódulo sólido de 4 mm. subpleural. Nodulos solidos menores de 3 mm de diámetro en ambos lóbulos superiores (2 en el derecho 1 en el izquierdo). Atelectasias subsegmentarias del lóbulo medio derecho y de la língula. Pequeño foco de enfisema centro-lobulillar en el segmento basal antero-medial izquierdo. Superficies pleurales y pericardio sin alteraciones. Corazón en tamaño normal alto. Grandes vasos mediastínicos de trayecto y calibre normales. Como variante anatómica se aprecia la arteria carótida izquierda emergiendo del tronco arterial braquiocefalico derecho. Ateromatosis cálcica aórtica. No se observan linfonodos mediastínicos aumentados de tamaño. Esqueleto torácico sin alteraciones. Pequeña hernia hiatal por deslizamiento.
Impresión: Pequeños nódulos pulmonares de naturaleza indeterminada. Ateromatosis cálcica aórtica. Pequeña hernia hiatal por deslizamiento.